TC de tórax
Hallazgos: Adecuado contraste de arteria pulmonar y ramas principales. No se observa defectos de llene sugerentes de trombos. Tronco de la arteria pulmonar aumentado de calibre, mide 42 mm. Corazón aumentado de tamaño. Leve cantidad de líquido pericárdico. Aorta permeable, la porción ascendente mide 46 mm y la descendente 33 mm. No se observa linfonodos mediastínicos mayores de 10 mm. Tráquea bronquial principal permeable. Pequeños focos de condensación periféricos de lóbulos inferiores. No se observa derrame pleural.
Impresión: Examen sin evidencias de tromboembolismo pulmonar. Dilatación de arteria pulmonar que puede traducir hipertensión pulmonar. Dilatación de aorta ascendente. Cardiomegalia. Pequeños focos de condensación atelectásicos periféricos bibasales.